TOMOGRAFÍA COMPUTADA DE TÓRAX
DESCRIPCIÓN DE HALLAZGOS: Arbol tráqueo bronquial principal permeable. No se observan focos de condensación. Nódulos pulmonares de 3 mm. en el segmento anterior del lóbulo superior derecho (imagen 48 y 58), el primero de estos presenta una disminución en la atenuación respecto a examen previo. No se observa derrame pleural ni neumotórax. Cámaras cardíacas de tamaño normal. Vasos mediastínicos de calibre normal. No se identifican linfonodos mediastínicos aumentados de tamaño. Cambios postquirúrgicos de gastrectomía total con anastomosis a nivel de esófago distal supra-diafragmático. Esqueleto sin alteraciones.
IMPRESIÓN: Nódulos pulmonares en lóbulo superior derecho, estables.